Tomografía computada de tórax
Hallazgos: Tráquea y bronquios principales permeables. Pulmones poco insuflados, extensa opacidad de relleno alveolar que compromete lóbulo superior derecho, marginado por aumento de la densidad vidrio esmerilado. Atelectasia pasiva de segmentos basales de ambos lóbulos inferiores. Vía venosa yugular derecha con extremo distal en atrio derecho. Pequeña opacidad ovalada anterior a la vena cava superior, de aproximadamente 40 x 17 mm, sin realce significativo con administración de contraste ni signos de sangrado activo, podría corresponder a pequeño hematoma. Corazón globalmente aumentado de tamaño, tronco de arteria pulmonar de 32 mm. , sugerente de hipertensión pulmonar. Aorta torácica de calibre normal. No observo derrame pericárdico. Moderado derrame pleural bilateral. Significativa elevación del hemidiafragma derecho. Imagen de abdomen superior destaca signos de daño hepático crónico, hipertensión portal, y ascitis severa.
Impresión: Extenso foco de consolidación heterogéneo en lóbulo superior derecho. Atelectasia pasiva de ambos lóbulos inferiores, derrame pleural bilateral de moderada cuantía. Pequeña colección sin signos de sangrado activo anterior a la vena cava superior. Signos de hipertensión portal, ascitis severa.